TOMOGRAFÍA COMPUTADA DE TÓRAX

HALLAZGOS:
Árbol tráqueo-bronquial principal permeable. Respecto a exámenes previos, han aumentado significativamente las opacidades en vidrio esmerilado, asociándose a múltiples pequeños focos de relleno alveolar, comprometiendo las regiones centrales de los lóbulos inferiores y posteriores de los lóbulos superiores. Focos de condensación en segmentos basales de ambos lóbulos inferiores, a derecha de leve mayor tamaño. Leve derrame pleural derecho y derrame laminar a izquierda. Grandes vasos mediastínicos de trayecto y calibre normales. No se observa linfonodos mediastínicos aumentados de tamaño. Corazón de tamaño normal.

IMPRESIÓN:
Opacidades en vidrio esmerilado y de relleno alveolar bilaterales. En el contexto clinico de la paciente, el diagnóstico diferencial debe considerar focos de hemorragia alveolar vs focos neumónicos. Leve derrame pleural derecho y laminar a izquierda.